Informe de TC de tórax
Hallazgos: Vía aérea principal permeable, con engrosamiento difuso de las paredes bronquiales. No se observa focos de condensación. Leve enfisema pulmonar de septal y trazas de enfisema centrolobulillar. Tenue aumento de densidad del parénquima pulmonar en vidrio esmerilado difuso. Densidades micronodulares en vidrio esmerilado los lóbulos superiores predominio periférico. Nódulo pulmonar sólido de 5 mm en el segmento basal anterior del lóbulo inferior derecho (imagen 185). Superficie pleural lisa, sin derrame. Tiroides aumentada de tamaño, con nódulos hipodensos bilaterales. Grandes vasos mediastínicos de calibre conservado, con calcificaciones parietales en la aorta. Corazón de tamaño normal. Calcificaciones coronarias. No se observa derrame pericárdico. Hernia hiatal por deslizamiento. No se observa linfonodos mediastínicos mayores de 10 mm. Algunos linfonodos paracardíacos derechos de hasta 6 mm. Disminución de altura anterior del cuerpo vertebral T12. Aerobilia.
Impresión: Leve enfisema pulmonar, signos de bronquiolitis respiratoria y tenue vidrio esmerilado difuso, posiblemente en relación con hábito tabáquico. Pequeño nódulo pulmonar del lóbulo inferior derecho, de naturaleza indeterminada. Bocio nodular. Ateromatosis aortocoronaria. Hernia hiatal. Acuñamiento vertebral dorsal inferior.